Informe de TC de tórax

Descripción de hallazgos:
Tráquea y bronquios principales permeables. Pulmones de volumen y arquitectura normal, sin signos de compromiso inicial. Pequeños nódulos menores de 4 mm campo pulmonar derecho (73, 68, 66) de aspecto indeterminado. Calcificaciones de arteria coronaria DA, y escasa calcificación del arco aórtico y aorta descendente. Corazón y grandes vasos de calibre y trayecto normales.

Impresión diagnóstica:
Nódulos pulmonares subcentimétricos de aspecto indeterminado. Ateromatosis aorto coronaria.